Informe de TC de tórax
Descripción de hallazgos: Vía aérea principal permeable. Cambios postquirúrgicos de lobectomías inferior derecha y media, con hiperinsuflación compensatoria pulmonar izquierda, sin cambios. Han aparecido opacidades nodulares centrolobulillares en vidrio esmerilado, parcialmente confluentes, en el segmento anterior del lóbulo derecho. Estabilidad del pequeño nódulo pulmonar de 2 mm en el segmento posterior del lóbulo derecho (imagen 145). No han aparecido otros nódulos. Discreta cantidad de líquido pleural residual en el receso costovertebral derecho. Corazón de tamaño normal. Pericardio fino. Grandes vasos mediastínicos permeables, de calibre normal. No se observan linfonodos aumentado de tamaño. Contenido líquido del esófago medio y distal. No se identifican lesiones óseas de aspecto agresivo.
Impresión: Aparición de nódulos centrolobulillares en el lóbulo derecho, de aspecto inflamatorio-infeccioso. Resto del estudio sin cambios significativos que consignar.